Informe de TC de tórax
Hallazgos: Arbol tráqueo bronquial principal permeable. Nódulo de morfología lineal en plano cisural accesorio a izquierda, que mide 6 mm. Nódulo de 3 mm en segmento lingular superior. Pequeñas opacidades periféricas en vidrio esmerilado en segmento basal lateral de ambos lóbulos inferiores. No observo derrame pleural. Aorta con algunas calcificaciones ateromatosas en el cayado, arteria pulmonar de calibre normal. No hay adenopatías mediastínicas. Corazón de tamaño normal. Pericardio fino.
Impresión: Dos pequeños nódulos pulmonares de aspecto indeterminado. Pequeñas opacidades periféricas en vidrio esmerilado bibasales.